TC DE TÓRAX
HALLAZGOS: Traquea y bronquios principales permeables, de calibre y trayecto conservado. A nivel de los bronquios segmentarios se observa leve irregularidad de sus paredes. Grandes vasos de calibre y trayecto normales. La aorta ascendente mide 33 mm, la aorta descendente mide 28 mm. El tronco de la arteria pulmonar mide 29 mm. Ateromatosis cálcica de aorta a nivel de aorta descendente, cayado y aorta ascendente, arteria subclavia izquierda, tronco braquiocefálico, arteria subclavia derecha y arterias coronarias. Corazón de tamaño normal. Se observa leve derrame pericárdico. Adenopatía paratraqueal inferior derecha de hasta 10 mm. En el parénquima pulmonar se observa engrosamiento intersticial de tipo reticular, asociado a imágenes de panal de abejas y bronquiectasias por tracción hacia la base del pulmón derecho, con gradiente cráneo caudal. En la base del pulmón izquierdo y en el segmento inferior de la língula se observan condensaciones con disminución de volumen. En estos mismos segmentos pulmonares se observan áreas de engrosamiento septal asociado a imágenes en vidrio esmerilado y bronquiectasias por tracción. Aumento de densidad en vidrio esmerilado del lóbulo superior derecho y lóbulo medio No se observan nódulos pulmonares.
IMPRESIÓN DIAGNÓSTICA: Enfermedad intersticial difusa de tipo fibrótica. Condensación lingular y basal izquierda con aspecto de neumonia. Se sugiere control. Ateromatosis cálcica de aorta y tronco supraaórticos. Leve derrame pericárdico.